TOMOGRAFÍA COMPUTADA DE TÓRAX

DESCRIPCIÓN DE HALLAZGOS:
Árbol tráqueo-bronquial principal permeable. Grandes vasos mediastínicos de trayecto y calibre normal. Pulmones adecuadamente insuflados, sin evidencias de condensación. Nódulo de 4,3 mm. en el segmento anterior del lóbulo superior derecho. Nódulo de 3,5 mm. de diámetro en el lóbulo medio. Dos nódulos pulmonares en el segmento basal lateral del lóbulo inferior izquierdo, de 4,2 y 3,5 mm. Bandas atelectásicas en ambos lóbulos inferiores No se observa derrame pleural ni neumotórax. Linfonodos mediastínicos menores a 10 mm . Corazón de tamaño normal.

IMPRESIÓN DIAGNÓSTICA:
Nódulos pulmonares bilaterales, de naturaleza indeterminada, sin variación en comparación a examen previo.